TC DE TÓRAX

DESCRIPCIÓN DE HALLAZGOS:
Árbol traqueo-bronquial principal permeable. Parénquima pulmonar con áreas de atenuación en vidrio esmerilado y opacidades reticulares, de predominio basal, de distribución predominantemente subpleural, asociado a líneas irregulares y algunas bronquiectasias por tracción, que no ha variado significativamente en extensión respecto a examen previo, aunque ha disminuido levemente el vidrio esmerilado. No se observa panalización. Atelectasias subsegmentarias en lóbulo medio y língula. No se observa focos de condensación ni derrame pleural. No se observan linfonodos mediastínicos aumentados de tamaño. Linfonodos calcificados de hasta 9 mm. Grandes vasos mediastínicos de trayecto y calibre normal. Placas calcificadas en aorta y arterias coronarias. Corazón de tamaño normal. Dilatación de esófago torácico, que impresiona en contexto de esclerodermia. Bocio nodular.

IMPRESIÓN DIAGNÓSTICA:
Signos de enfermedad pulmonar intersticial difusa con fibrosis, posiblemente en relación con enfermedad de base, estable respecto a 2012. Bocio nodular.